Informe de TC de tórax

Descripción de hallazgos:
Se compara con Tac previo del 28 / 06 / 2011. Las imágenes de aumento de grosor septal y del intersticio axial en ambos pulmones no han variado. Nódulo del segmento basal anterior del lóbulo inferior derecho adyacente de 4 mm, sin variaciones. Nódulo del segmento basal lateral del lóbulo inferior izquierdo de 4,7 mm, sin variaciones. En mediastino no se observa cambios significativos. No se observa aumento de tamaño de linfonodos. Cámaras cardiacas de tamaño normal. Discreto aumento de grosor pericárdico.